Informe de TC de tórax

Hallazgos:
Árbol traqueo-bronquial principal permeable. No se observa imágenes de condensación ni nódulos mayores de 5 mm. Superficies pleurales y pericardio sin alteraciones. Corazón de tamaño normal. Pequeña calcificación de la válvula aórtica. Grandes vasos mediastínicos de trayecto y calibre normal. Placas de ateroma calcificadas en aorta descendente y arterias coronarias. Pequeña calcificación en la raíz aórtica. En la región tubular de aorta ascendente no se observan placas de calcio No se observa linfonodos mediastínicos aumentados de tamaño. Pequeño nódulo sólido de 6 mm en el plano subcutáneo de la pared torácica pectoral medial derecho.

Impresión diagnóstica:
Ateromatosis aortocoronaria. Nódulo subcutáneo pared torácica anterior, inespecífico.